TOMOGRAFÍA COMPUTADA DE TÓRAX

ANTECEDENTES:
Delirium en estudio. Sospecha de enfermedad pulmonar difusa. Obs EPOC.

HALLAZGOS:
Tráquea y bronquios permeables. Engrosamiento bronquial bilateral. Artefactos de movimiento que limitan parcialmente la evaluación de los lóbulos inferiores. Enfisema pulmonar moderado a severo, mayor en la regiones medias y superiores. No se observan focos de condensación o nódulos sospechosos. No hay signos sugerentes de una enfermedad intersticial. No se observa derrame pleural. Aorta torácica y arteria pulmonar de calibre conservado. Placas de ateroma en la pared aórtica. Corazón de tamaño normal. No se observan adenopatías hiliares o mediastínicas. Linfonodos cervicales inferiores y axilares normales. Circulación colateral por la pared del esófago. Estructura ósea sin lesiones destructivas o infiltrativas.

IMPRESIÓN DIAGNÓSTICA:
Examen sin hallazgos sugerentes de enfermedad intersticial. Enfisema pulmonar. Aterosclerosis aórtica.